TC de tórax
Descripción de hallazgos: Se obtiene contraste adecuado de arteria pulmonar y sus ramas. El tronco de la arteria pulmonar mide 3.1 cm de diámetro. No se identifican defectos de llene sugerentes de trombos. Relación VD-VI menor de 1. Cardiomegalia con aumento de tamaño de la aurícula izquierda, la que mide 7,8 x 7,6 cm. Aorta ascendente con un diámetro de 3.6 cm No se observa linfonodos mediastínicos aumentados de tamaño. Árbol traqueobronquial permeable. Moderado derrame pleural bilateral asociado a engrosamiento de los septos interlobulillares, intersticio axial y peribroncovascular.
Impresión diagnóstica: Examen negativo para tromboembolismo pulmonar. Signos de edema intersticial. Moderado derrame pleural bilateral. Leve cardiomegalia con crecimiento auricular izquierda.